Informe de TC de tórax
Descripción de hallazgos: Vía aérea central permeable. Parénquima pulmonar de volumen y arquitectura normal, las opacidades en vidrio esmerilado del lóbulo superior derecho descritas en estudio previo (tomografía de enero 2018) han disminuido de densidad. No se observan nuevas opacidades pulmonares. Las superficies pleurales, y el pericardio no muestran alteraciones. Corazón y grandes vasos mediastino de calibre y trayecto normal, no observo adenopatías mediastínicas. Reservorio subcutáneo pared torácica superior derecha con extremo distal de catéter en aurícula derecha. Leve calcificación aórtica y coronaria.
Impresión diagnóstica: Sin evidencia de diseminación torácica. Disminución de la densidad de opacidad de aspecto inflamatorio en lóbulo superior derecho.